Informe de TC de tórax

ANTECEDENTES CLINICOS: Lobectomía inferior y media derecha. El neumotórax basal derecho se ha reabsorbido. Persiste pequeño derrame pleural basal derecho. La opacidad nodular del segmento superior del lobulo inferior izquierdo ha desaparecido. No se observan focos de condensación ni signos de enfermedad intersticial. Grandes vasos mediastínicos de trayecto y calibre normal. No se observan linfonodos hiliares o mediastínicos aumentados de tamaño. Corazón de tamaño normal.

Impresión:
Control Ca pulmonar operado. Desaparición del nódulo pulmonar izquierdo.